TC de tórax
Hallazgos: Árbol tráqueo-bronquial principal permeable. Grandes vasos mediastínicos de trayecto y calibre normal. Pulmones hipoinsuflados. Focos de condensación y áreas de atenuación en vidrio esmerilado en ambos pulmones asociados a imágenes centrolobulillares en árbol en brote. Condensación global del LII asociado a moderado derrame pleural. Bronquiectasias en lóbulo superior e inferior derechos. Adenopatías subcarinales y paratraqueales de 10 y 12 mm respectivamente. Corazón de tamaño normal. Cánula endotraqueal bien posicionada. Sonda enteral con extremo distal avanzado hasta estomago. Nódulo tiroideo de 8 mm en lóbulo izquierdo y otro de de igual tamaño en el lóbulo derecho.
Impresión: Neumonia multifocal asociada a derrame pleural moderado izquierdo. Nódulos tiroideos.